Tomografía computada de tórax

Hallazgos:
Árbol tráqueo-bronquial principal con secreciones mucosas en traquea inferior y bronquio derecho. Grandes vasos mediastínicos de trayecto y calibre normal. Fina banda atelectásica basal izquierda. Enfisema paraseptal predominantemente en lóbulos superiores, sin sombras de condensación ni nódulos. No se observa derrame pleural. No se observa linfonodos mediastínicos aumentados de tamaño. Corazón de tamaño normal.

Impresión diagnóstica:
Leve enfisema pulmonar.